Informe de TC de tórax
Descripción de hallazgos: Examen con suficiente opacificación de la arteria pulmonar y sus ramas. Se observan defectos de llene hipodensos compatibles con trombos de aspecto agudo de la arterias pulmonares para el segmento anterior, apical y posterior del LSD, segmento anterior y apicoposterior del LSI y posiblemente en língula y segmento antero medial del LII. Tronco de la arteria pulmonar de 25 mm de diámetro. Cámaras cardiacas de tamaño conservado, con relación VD/VI < 1. Grandes vasos mediastínicos sin alteraciones. No se observan linfonodos mediastínicos aumentados de tamaño. Derrame pleural bilateral leve, con atelectasias pasivas. Árbol traqueo-bronquial principal permeable. Pulmones sin imágenes de condensación ni nódulos mayores a 4 mm. Signos de osteólisis y esclerosis de las plataformas vertebrales de T9 y T10 con masa de partes blandas y cambios inflamatorios adyacentes al disco intervertebral, en el contexto de espondilodiscitis conocida, con cambios postquirúrgicos de resección de elementos posteriores de T8-T10. Catéter venoso central con extremo distal en vena cava superior.
Impresión: Tromboembolismo pulmonar agudo bilateral, sin signos de sobrecarga del VD. Derrame pleural bilateral y atelectasias pasivas. Signos de espondilodiscitis T9-T10 y cambios post quirúrgicos de elementos posteriores de T8-T10, sin variaciones significativas.